TC de tórax

Hallazgos:
Adecuado contraste de la arteria pulmonar y sus ramas, no se identificaron defectos de llenado que sugieran trombos. Tronco de la arteria pulmonar de calibre normal. Aorta torácica de calibre normal. Corazón con dilatación de la aurícula izquierda. Calcificaciones en el anillo mitral. No se observa derrame pericárdico ni pleural. Tampoco adenopatías. Vía aérea principal permeable. No se observa focos de condensación ni nódulos pulmonares de carácter sospechoso. Sin lesiones óseas de carácter agresivo. Tornillos en ambas cabezas humerales.

Impresión:
Sin evidencias de tromboembolismo pulmonar.